TOMOGRAFÍA COMPUTADA DE TÓRAX

DESCRIPCIÓN DE HALLAZGOS:
Árbol traqueo-bronquial principal permeable. Bronquiectasia aislada en el LID. Parénquima pulmonar sin imágenes de condensación. Nódulo de 3 mm LSD (Im 60). Otros de 2 mm LID (Im 100) y 2 mm LSI (Im 46) No se observan linfonodos mediastínicos aumentados de tamaño. Corazón de tamaño normal. Pericardio sin alteraciones. Grandes vasos mediastínicos de trayecto y calibre normales. Calcificaciones parietales de arteria aorta y sus ramas coronarias. No se observa derrame pleural. Esqueleto torácico sin lesiones destructivas.

IMPRESIÓN DIAGNÓSTICA:
Pequeños nódulos pulmonares de naturaleza indeterminada. Ateromatosis aortocoronaria